INFORME DE TC DE TÓRAX

HALLAZGOS:
Árbol traqueo-bronquial principal permeable. No se identifican nódulos pulmonares aspecto sospechoso ni focos de condensación. Bandas atelectásicas subsegmentarias en las bases de ambos campos pulmonares. No se identifica derrame pleural ni pericárdico. Corazón de tamaño normal. Grandes vasos mediastínicos de trayecto calibre habitual. No se identifican adenopatías mediastínicas. Esqueleto torácico sin lesiones destructivas evidentes.

IMPRESIÓN:
Examen sin hallazgos de significado patológico.